Tomografía computada de tórax

Descripción de hallazgos:
Árbol traqueo-bronquial principal permeable. Leve engrosamiento bronquial y se identifica contenido hipodenso en los bronquios subsegmentarios para la língula. Pulmones adecuadamente insuflados, sin imágenes de condensación ni nódulos mayores de 6 mm. Opacidad segmentarias en la língula de aspecto atelectásico. Imágenes micronodulares centrilobulillares y con distribución en árbol en bronte en el segmento basal lateral del LII Superficies pleurales y pericardio sin alteraciones. Corazón de tamaño normal. Grandes vasos mediastínicos de trayecto y calibre normales. No se observan linfonodos mediastínicos aumentados de tamaño. Esqueleto torácico sin lesiones.

Impresión diagnóstica:
Banda atelectásica en el segmento inferior de la língula Engrosamiento de las paredes bronquiales asociado a foco de bronquiolitis respiratoria en el LII de probable origen inflamatorio-infeccioso. Examen sin evidencia de lesión traumática